Informe de TC de tórax
Descripción de hallazgos: Traquea y bronquios permeables, de calibre normal. Extensas opacidades en vidrio esmerilado bilaterales que comprometen todos los lóbulos y bandas atelectásicas en la base derecha. Las opacidades afectan casi un 50% del volumen pulmonar. Superficies pleurales normales, sin derrame. Aorta torácica y arteria pulmonar de calibre conservado. Algunas placas de calcio en la pared aórtica y arterias coronarias. Corazón de tamaño normal. Linfonodos hiliares y mediastínicos de tamaño normal. No se identifican lesiones óseas.
Impresión: Hallazgos altamente sugerentes de neumonia covid19.